Informe de TC de tórax
Descripción de hallazgos: Árbol tráqueo-bronquial principal permeable. Grandes vasos mediastínicos de trayecto y calibre normal. Calcificaciones aórticas y coronarias. Enfisema centrolobulillar y paraseptal de predominio en lóbulos superiores. Opacidades reticulares y en vidrio esmerilado de predominio basal periférico, hallazgos inespecíficos. Calcificaciones hiliares derechas. Nódulo de 3 mm en segmento apical de LSD, sin cambios. Nódulo de 6 mm en relación a cisura menor, sin cambios No se observa derrame pleural. No se observa linfonodos mediastínicos aumentados de tamaño. Corazón de tamaño normal. Clips quirúrgicos de revascularización miocárdica.
Impresión diagnóstica: Nódulos pulmonares estables en número y tamaño respecto a control previo. Enfisema pulmonar.